INFORME DE TC DE TÓRAX
ANTECEDENTES: Se cuenta con TC torax de enero 2013 para comparar. Traquea y bronquios principales permeables. Traqueocele lateroinferior derecho a nivel de las clavículas. Persiste lesión nodular de aspecto quístico en el segmento basal posterior de lóbulo inferior derecho, de similares características y tamaño que el examen previo. Bandas atelectasicas en ambos ápices, de aspecto residual. Superficies pleurales lisas, sin derrame. Vasos mediastinicos de calibre y trayecto conservado. Corazon de tamaño conservado. Pericardio sin alteraciones No se observan lionfonodos mediastinicos ni hiliares mayores a 10mm.
IMPRESIÓN: Masa pulmonar de aspecto quístico ubicado en lóbulo inferior derecho, sin cambios con respecto al examen previo.